TC de tórax

Hallazgos:
Árbol tráqueo-bronquial principal permeable. Grandes vasos mediastínicos de trayecto y calibre normal. Se compara con tomografía previa del 04.04.11 no observado variación significativa en el tamaño de los nódulos pulmonares bilaterales. No han aparecido nuevos nódulos pulmonares. No se observa derrame pleural. No se observa linfonodos mediastínicos aumentados de tamaño. Corazón de tamaño normal.

Impresión diagnóstica:
Pequeños nódulos pulmonares bilaterales, sin cambios con respecto a control previo.